TC de tórax

Descripción de hallazgos:
Se logra adecuado contraste a nivel de arteria pulmonar y ramas segmentarias. No se observan defectos de llene sugerentes de trombos. Arteria pulmonar a nivel de la bifurcación de calibre normal. Cámaras cardiacas de tamaño normal, sin desviación de septo y con relación VD/VI menor a 1. Árbol tráqueo-bronquial principal permeable. Grandes vasos mediastínicos de trayecto y calibre normal. Arco aórtico con múltiples calcificaciones. Pulmones bien insuflados, presenta importantes compromiso en panal de abeja de predominio basal y periférico. En este control ha aumentado la densidad de los segmentos basales izquierdos, por compromiso del tejido intersticial, el cual se observa engrosado. Persisten los nódulos del LID de similar tamaño. No se observa derrame pleural. No se observa linfonodos mediastínicos aumentados de tamaño.

Impresión diagnóstica:
Examen sin evidencias de tromboembolismo pulmonar. Aumento de la densidad basal izquierda que puede estar en contexto inflamatorio de su enfermedad o infeccioso sobreagregado. Nódulos basales derecho de sin variaciones significativas.